TOMOGRAFÍA COMPUTADA DE TÓRAX
DESCRIPCIÓN DE HALLAZGOS: Se logra adecuado contraste a nivel de arteria pulmonar y ramas segmentarias. No se observan defectos de llene sugerentes de trombos. Arteria pulmonar a nivel de la bifurcación de calibre normal. Cámaras cardiacas de tamaño normal, sin desviación de septo y con relación VD/VI menor a 1. Árbol tráqueo-bronquial principal permeable. Grandes vasos mediastínicos de trayecto y calibre normal. Pulmones bien insuflados. Condensaciones bibasales de aspecto hipoventilatorio. No se observa derrame pleural. No se observa linfonodos mediastínicos aumentados de tamaño. Parcialmente en cortes altos se logra evidenciar aumento de partes blandas subglótico asimétrico que impresiona estenosar la columna aérea.
IMPRESIÓN: Examen negativo para tromboembolismo pulmonar. Condensaciones bibasales, Aumento de partes blandas subglótico que se sugiere estudio dirigido.